INFORME DE TC DE TÓRAX

HALLAZGOS:
Examen técnicamente adecuado, con buena opacificación de la arteria pulmonar y sus ramas. No se observan defectos de llene en el árbol arterial pulmonar compatibles con trombos. Tronco de la arteria pulmonar de 28 mm de diámetro. Cámaras cardiacas aumentadas de tamaño, con relación VD/VI < 1. No se observar derrame pericardico. Electrodo de marcapaso con extremo distal en el ventrículo derecho. Grandes vasos mediastínicos sin alteraciones. Árbol traqueo-bronquial principal permeable. Pulmones adecuadamente insuflados, sin imágenes de condensación. Algunas opacidades reticulares periféricas en la porción declive de ambos lóbulos inferiores, que pueden estar en contexto de hipoventilación. No se identifica derrame pleural. No se observan linfonodos mediastínicos aumentados de tamaño. Esqueleto torácico sin lesiones traumáticas ni infiltrativas evidentes. Espondilosis dorsal. Clips quirúrgicos en el lecho vesicular.

IMPRESIÓN:
Examen sin evidencias de tromboembolismo pulmonar. Cardiomegalia.